Informe de TC de tórax
Descripción de hallazgos: Colección hidroaérea adyacente a la pared posterior del esófago, que se extiende desde el nivel del cayado aórtico hasta la región subcarinal, con un diámetro aproximado de 21 x 30 x 68 mm en los ejes transverso, anteroposterior y cefalocaudal, respectivamente, asociado a engrosamiento de la pared esofágica y el tejido adiposo vecino. Hay un trayecto inflamatorio con gas en su interior que se extiende desde la colección hasta la región cervical izquierda paratiroidea sin exteriorizarse. Linfonodos mediastínicos levemente aumentados de tamaño. Traquea y bronquios principales permeables. No se observan focos de condensación. Banda atelectásica basal derecha. Vasos mediastínicos permeables, de calibre conservado. Corazón de tamaño normal. No se observa derrame pleural ni pericárdico. Quiste hepático de 33 mm en segmento II-IV
Impresión: Colección paraesofágica, secundaria probablemente a perforación de esófago, asociado a un trayecto hacia la región cervical izquierda no exteriorizado.